TC DE TÓRAX

HALLAZGOS:
Árbol traqueobronquial principal permeable. Leve enfisema centrolobulillar. Atelectasia parcial y condensación de los segmentos basales del LII, con ascenso del hemidiafragma ipsilateral. Atelectasias subsegmentarias en LID. Derrame pleural marginal izquierdo. Grandes vasos mediastínicos de calibre y trayecto normales. Corazón de tamaño normal. Reservorio de quimioterapia ubicado en hemitorax izquierdo y catéter venoso central de ingreso periférico, ambos con extremos distales insinuados en aurícula derecha. No se observan linfonodos mediastínicos aumentados de tamaño. Esqueleto toráxico sin lesiones óseas traumáticas ni destructivas.

IMPRESIÓN:
Enfisema pulmonar leve. Atelectasia parcial y condensación basal izquierda asociada a ascenso del hemidiafragma ipsilateral. Derrame pleural marginal izquierdo. Atelectasias subsegmentarias en LID.